TC de tórax
Descripción de hallazgos: Artefacto de movimiento respiratorio, que degrada la calidad de imagen. Adecuado contraste de arteria pulmonar y ramas principales. No se observa defectos de llene sugerentes de trombos. Tronco de la arteria pulmonar de calibre normal. Cámaras cardiacas de tamaño normal, sin desviación del septo y con relación VD/VI menor a 1. Aorta torácica de calibre normal. No se observa linfonodos mediastínicos aumentados de tamaño. Linfonodos hiliares bilaterales de hasta 9 mm a derecha. Árbol tráqueo-bronquial principal permeable. No se observa focos de condensación. Finas atelectasias subsegmentarias bibasales. No se observa derrame pleural ni neumotórax. Lesión focal hepática hipodensa en segmento VII de 28 mm y otras imágenes focales múltiples de hasta 26 mm, de aspecto quístico. Pequeño nódulo hipodenso tiroideo izquierdo.
Impresión: Examen sin evidencias de tromboembolismo pulmonar. Linfonodos hiliares levemente aumentados de tamaño. Lesión focal hepática de naturaleza indeterminada y posibles quistes hepáticos.